TOMOGRAFÍA COMPUTADA DE TÓRAX

HALLAZGOS:
Árbol traqueo-bronquial principal permeable. Nódulo subsólido en segmento apicoposterior de LSI de bordes espiculados, de 54 mm de extensión, que contacta la superficie pleural, sin cambios significativos. Leve aumento de tamaño de nódulo en vidrio esmerilado del segmento superior del LID (imagen 153), mide 13 mm (antes 11 mm). Nódulo sólido en segmento basal lateral de LII (imagen 247) de 4 mm. Imágenes quísticas periféricas en segmento basal posterior del LID, sin cambios. Neumotórax loculado intercisural apical derecho, sin cambios. No se observa condensación. No se observa derrame pleural. Grandes vasos mediastínicos de calibre y trayecto normal. Placa de ateroma hipodensa de superficie ulcerada en el arco aórtico, sin cambios. Corazón de tamaño normal. Pequeños nódulos hipodensos tiroideos bilaterales, sin cambios. Pequeña hernia hiatal. No se observa linfonodos de tamaño aumentado. Cambios degenerativos de columna dorsal. Resto de esqueleto torácico sin lesiones.

IMPRESIÓN:
Persistencia del nódulo subsólido del lóbulo superior izquierdo sospechoso de neoplasia primaria pulmonar. Nódulos subsólido en el lóbulo inferior derecho. Nódulo sólido en segmento basal lateral de LII, inespecífico. Neumotórax loculado apical derecho.